Informe de TC de tórax
Descripción de hallazgos: Árbol traqueobronquial principal permeable. Engrosamiento bronquial difuso bilateral. Pequeño divertículo traqueal de 4 mm en su tercio superior. Enfisema centrolobulillar y paraseptal leve, mayor en lóbulos superiores. No se observa panalización. Bandas atelectásicas subsegmentarias bibasales. No se observan focos de condensación ni nódulos pulmonares mayores de 5 mm. No se aprecia derrame pleural ni pericárdico. Grandes vasos mediastínicos de trayecto y calibre habitual. Placas parietales calcificadas en un arco aórtico y aorta descendente. No se observan linfonodos mediastínicos aumentados de tamaño. Corazón de tamaño normal. Esqueleto óseo torácico sin lesiones de aspecto agresivo. Cambios degenerativos dorsolumbares.
Impresión: Estudios sin signos de enfermedad pulmonar intersticial difusa. Enfisema pulmonar leve. Ateromatosis aórtica.